Informe de TC de tórax
Hallazgos: Árbol traqueo bronquial principal permeable. No se observa focos de condensación. En pulmón derecho, en lóbulo medio, segmento medial se observa un nódulo cavitado de 6 mm de diámetro, sin cambios (imagen 169). Opacidades nodulares parcialmente definidas de 6 y 9 mm de diámetro máximo respectivamente, sin cambios en segmento basal lateral del lóbulo inferior derecho (imagen 242). En pulmón izquierdo en el lóbulo inferior segmento superior, adyacente al cisura oblicua se observa nódulo cavitado de 8 mm, sin cambios (imagen 128). En lóbulo inferior izquierdo, segmento basal lateral se observa opacidad nodular de 8 mm, sin cambios (imagen 231). Otras pequeñas opacidades nodulares menores de 4 mm bilaterales, también sin cambios. Corazón de tamaño normal. Grandes vasos mediastínicos de trayecto y calibre normales. Reservorio en hemitórax derecho, con catéter venoso yugular con extremo distal en vena cava superior. No se observa adenopatías mediastínicas ni hiliares. Esqueleto torácico sin lesiones destructivas.
Impresión: Nódulos y opacidades nodulares pulmonares bilaterales sin cambios significativo respecto a estudio previo.